Tomografía computada de tórax
Hallazgos: Tráquea y bronquios principales permeables. Bronquiectasias cilíndrica de lóbulo inferior derecho. Atelectasias subsegmentarias en ambos lóbulos inferiores. No observo nódulos pulmonares mayores de 4 mm. Nódulo parcialmente calcificado en el plano pleural adyacente al segmento anterior del lóbulo superior izquierdo de aproximadamente 10 mm. No observo derrame pleural ni pericárdico. Marcapaso con extremos de catéter en aurícula y ventrículos derechos. Ganglios mediastínicos de ubicación paratraqueal inferior y subcarinales, estos últimos parcialmente calcificados. Calcificación coronaria. Calcificación del botón aórtico.
Impresión diagnóstica: Bronquiectasia del lóbulo inferior derecho. Atelectasia en ambos lóbulos inferiores. Nódulo indeterminado parcialmente calcificado del plano pleural en relación a lóbulo superior izquierdo. Ateromatosis aorto-coronaria.